Tomografía computada de tórax
Hallazgos: En región pectoral de hemitórax izquierdo se identifica cateter de quimioterapia. Pulmones adecuadamente insuflados. En el vértice pulmonar derecho, se identifican dos lesiones nodulares, de 5 y 2 mm, redondeadas y parcialmente delimitadas. Nodulo de 4 mm. en segmento anterior del LSD. En el campo pulmonar izquierdo, en el lobulo superior, en su aspecto posterior se identifica otra imagen nodular de 2 mm. No se observan imágenes de condensación. Contornos hiliares y mediastínicos sin alteraciones. Adenopatía mediastínica calcificada de 7 mm. No se observa derrame pleural ni neumotórax. Silueta cardiaca de tamaño normal. Calcificaciones parietales aorticas. En el 10° cuerpo vertebral, en relación a la emergencia de las raíces nerviosas a izquierda, se identifica imagen nodular, con densidad de partes blandas, de 16 x 13 mm la que podría corresponder a lesión quistica de raiz neural. Se identifica otra imagen de similares características, de 11 x 13 mm, en relación al 8° cuerpo vertebral, a derecha. IT: Pequeños nodulos pulmonares de naturaleza indeterminada.